TC de tórax

Hallazgos:
Árbol traqueobronquial principal permeable. Pulmones adecuadamente insuflados, sin imágenes de condensación, ni nódulos mayores a 5 mm. No se observa derrame pleural ni pericardico. Corazón de tamaño normal. Grandes vasos mediastínicos de trayecto y calibre conservados. No se observan linfonodos mediastínicos aumentados de tamaño. Esqueleto torácico sin lesiones destructivas ni infiltrativas. No se identifica inclinación esternal significativa. Indice de Haller de 3,02.

Impresión:
Estudio torácico sin hallazgos patológicos significativos. Índice de Haller en rango de leve pectum excavatum.